TC DE TÓRAX

DESCRIPCIÓN DE HALLAZGOS:
Examen técnicamente adecuado, con buena opacificación de la arteria pulmonar y sus ramas. No se observan defectos de llene en el árbol arterial pulmonar compatibles con trombos. Tronco de la arteria pulmonar de 30 mm de diámetro. Cámaras cardiacas aumentadas de tamaño en forma global, con relación VD/VI < 1. Grandes vasos mediastínicos sin alteraciones. No se observan linfonodos mediastínicos aumentados de tamaño. Mínimo derrame pericárdico. Leve derrame pleural bilateral Árbol traqueo-bronquial principal permeable. Pulmones moderadamente insuflados, sin nódulos sospechosos, con condesación atelectásica basal posterior izquierda y algunas bandas atelectásicas en segmento apical del LSD y basales posteriores bilaterales. Imagen esclerótica irregular de aspecto no agresivo en el centro de la cabeza humeral izquierda. Nódulos tiroideos hipodensos bilaterales de hasta 6mm.

IMPRESIÓN:
Examen sin evidencias de tromboembolismo pulmonar. Leva cantidad de derrame pleural bilateral.Condensación atelectásica basal posterior izquierda y atelectasias bilaterales. Nódulos tiroideos bilaterales.